Tomografía computada de tórax

Hallazgos:
Árbol tráqueo-bronquial principal permeable. Grandes vasos mediastínicos de trayecto y calibre normal, con placas ateromatosas calcificadas aórticas lineales. Pulmones bien insuflados, sin imágenes de condensación. Áreas de engrosamiento intersticial de tipo reticular, de predominio subpleural y levemente mayor en las bases, asociado a escasas bronquiectasias por tracción. Enfisema centroacinar bilateral mayor en los lóbulos superiores. Nódulo de 3 mm en segmento lateral del LID y otro central en el lóbulo medio de 4 mm. No se observa derrame pleural. Adenopatías mediastínicas subaórtica de hasta 19mm. Corazón de tamaño normal. Lipoma diafragmático izquierdo de 21mm.

Impresión:
Enfermedad pulmonar intersticial inicial, con escasos elementos de fibrosis. Enfisema pulmonar moderado. Nódulos pulmonares de aspecto indeterminado. Ateromatosis aórtica